Tomografía computada de tórax
Descripción de hallazgos: Examen con adecuada opacificación de la arteria pulmonar y sus ramas segmentarias. Se observan defectos de llene de ramas segmentarias de la arteria pulmonar ubicados en rama del segmento apical derecho, rama del segmento lateral del lóbulo medio derecho, rama del segmento basal posterior derecho, rama del segmento basal posterior izquierdo y rama del segmento basal lateral izquierdo. El tronco de la arteria pulmonar mide 22 mm. Relación ventrículo derecho, ventrículo izquierdo menor a 1. No se observa desviación del septum interventricular. Aorta y sus ramas principales permeables. Corazón de tamaño normal. Pulmones hipoinsuflados. Árbol traqueo bronquial principal permeable. Focos de condensación atelectásica en segmentos basales posteriores de ambos lóbulos inferiores. No se observan signos de neumotórax ni derrame pleural. No se observan linfonodos mediastínicos aumentado de tamaño. Incidentalmente se observa en cavidad abdominal moderado neumoperitoneo.
Impresión: Tromboembolismo pulmonar agudo sin signos de sobrecarga ventricular derecha. Focos de condensación atelectásica en ambos lóbulos inferiores. Neumoperitoneo.